TC DE TÓRAX
DESCRIPCIÓN DE HALLAZGOS: Árbol tráqueo-bronquial principal permeable. Grandes vasos mediastínicos de trayecto y calibre normal. Pulmones sin sombras de condensación. Banda atelectásica subsegmentaria en segmento medial de lóbulo medio Nódulo de 2mm en segmento posterior de lóbulo superior derecho. Malformación arterio-venosa entre arteria pulmonar de lóbulo inferior izquierdo y vena pulmonar inferior izquierda, mide hasta 5mm de diámetro máximo. No se observa derrame pleural. No se observa linfonodos mediastínicos aumentados de tamaño. Corazón de tamaño normal.
IMPRESIÓN DIAGNÓSTICA: Malformación arteriovenosa pulmonar izquierda. Pequeño nódulo pulmonar de naturaleza indeterminada. Pequeña banda atelectásica del lóbulo medio.